TC de tórax

Descripción de hallazgos:
Artefactos de movimiento respiratorio y adquisición en espiración. Examen con buena opacificación de la arteria pulmonar y sus ramas. No se observan defectos de llene en el árbol arterial pulmonar compatibles con trombos. Tronco de la arteria pulmonar de 27 mm de diámetro. Dilatación de la aorta ascendente, mide 46 mm. Cámaras cardíacas aumentadas de tamaño, a expensas de las cavidades izquierdas, con relación VD/VI < 1. Ateromatosis aórtica y de arterias coronarias. No se observan linfonodos mediastínicos aumentados de tamaño. Superficies pleurales y pericardio sin alteraciones. Ocupación por contenido hipodenso en bronquios para lóbulo medio y lóbulos inferiores. Nódulo de 5 mm en el segmento lateral del lóbulo medio (imagen 140). Opacidades en vidrio esmerilado mal definidas de predominio peribroncovascular en el lóbulo superior izquierdo. Pequeño foco de condensación y atelectasia en el segmento basal posterior del LII. Atelectasia de lóbulo medio. Aumento de tamaño difuso de la glándula tiroides. Lesión quística de 9 mm en la periferia del segmento II del hígado. Nódulo mamario derecho de 6 mm. Esqueleto torácico sin lesiones traumáticas ni infiltrativas evidentes.

Impresión diagnóstica:
Examen sin evidencias de tromboembolismo pulmonar. Pequeño foco de condensación y atelectasia basal izquierdo y opacidades en vidrio esmerilado en lóbulo superior izquierdo que pueden tener etiología inflamatoria-infecciosa. Atelectasia de lóbulo medio. Signos de ocupación bronquial de lóbulo medio y lóbulos inferiores. Cardiomegalia. Dilatación de la aorta ascendente. Ateromatosis aórtica y de arterias coronarias. Nódulo pulmonar derecho de naturaleza indeterminada. Bocio tiroídeo. Nódulo mamario derecho.